Tomografía computada de tórax

Hallazgos:
Árbol traqueo-bronquial principal permeable. Pulmones sin imágenes de condensación. Persisten algunas opacidades nodulares centrolobulillares en el lóbulo inferior izquierdo, de ubicación peribroncovascular y se han resuelto las del lóbulo superior. Nódulo de 6 mm paracisural en el segmento superior LII, (imagen 133), con aspecto de linfonodo intrapulmonar. Nódulo de 5 mm en el segmento basal anteromedial lóbulo inferior izquierdo (imagen 190), sin cambios. Superficies pleurales y pericardio sin alteraciones. Corazón de tamaño normal. Grandes vasos mediastínicos de trayecto y calibre normales. Ateromatosis calcificada de la aorta y vasos supraaórticos. Calcificaciones del plano valvular aórtico. No se observa linfonodos mediastínicos aumentados de tamaño. Esqueleto torácico sin lesiones traumáticas ni infiltrativas evidentes. Pequeña hernia hiatal. Calcificación en el espesor del tejido mamario izquierdo.

Impresión diagnóstica:
Disminución de los signos de bronquiolitis infecciosa pulmonares izquierdos. Pequeño nódulo pulmonar del lóbulo inferior izquierdo de naturaleza indeterminada, sin cambios. Ateromatosis aórtica y vasos supraaórticos. Hernia hiatal.